Tomografía computada de tórax
Hallazgos: Traquea y bronquios principales permeables. Persisten sin variación los pequeños engrosamientos nodulares pleurales en el plano de la cisura mayor derecha, y los diminutos nódulos en el lóbulo inferior derecho de menos de 4 mm, sin variación. No se demostró nuevas lesiones pulmonares nodulares. No hay derrame pleural ni neumotórax. Corazón y vasos del mediastino de calibre y trayecto normales. No hay adenopatías mediastínicas, tampoco en hilios pulmonares no supraclaviculares.
Impresión diagnóstica: Sin evidencia de diseminación torácica. Diminutos nódulos pulmonares y engrosamientos pleurales sin variación, lo que corresponde a comportamiento de lesiones benignas.